TC de tórax
Hallazgos: Tráquea y bronquios principales permeables, de calibre conservado. No se observan focos de condensación ni nódulos sospechosos. Escasas imágenes de enfisema en las regiones apicales. Algunas opacidades lineares finas asociadas a vidrio esmerilado en el parénquima adyacente distribuidas de forma central. Tenues opacidades en vidrio esmerilado en lóbulo inferior derecho, inespecífica. Bandas atelectásicas subsegmentarias basales. Superficie pleural y pericárdica sin alteraciones. Grandes vasos mediastínicos de calibre y trayecto normales. Corazón de tamaño normal. No se observan linfonodos aumentados de tamaño. Cambios degenerativos en columna dorsal. No se observan lesiones óseas infiltrativas.
Impresión: Opacidades en vidrio esmerilado inespecíficas basales, posiblemente de origen inflamatorio.